TC de tórax

Hallazgos:
Examen limitado por importantes artefactos respiratorios. Árbol traqueobronquial principal permeable con leve engrosamiento bronquial difuso. Nódulos centrolobulillares difusos y patrón en árbol en brote bilateral. Confluyen en focos de consolidación de distribución parchada en ambos lóbulos superiores e inferiores. Áreas de vidrio esmerilado asociado focos de condensación. Algunas lesiones quísticas aisladas de aproximadamente 5mm, con aglutinación en el segmento basal lateral derecha. Leve derrame pleural bilateral. Adenopatías mediastínicas e hiliares múltiples de hasta 14 mm. Pequeña adenopatía yuxtafrénica de 6 mm. Pericardio sin alteraciones Corazón de tamaño normal. Pequeña calcificación en arteria coronaria en territorio DA Arteria pulmonar de tamaño normal. Aorta de calibre y trayecto normales. Placas parcialmente calcificadas en aorta. Placa no calcificada en arteria subclavia izquierda no obstructiva. Arterias bronquiales no dilatadas No se observan lesiones óseas destructivas evidentes. Cambios degenerativos en columna dorsal. Nódulo suprarrenal derecho de 16 mm, de carácter inespecífico.

Impresión diagnóstica:
Focos de condensación multifocal asociado a extenso rellene bronquiolar bilateral, que probablemente corresponda fenómenos inflamatorio - Infecciosos en evolución. Hemorragia alveolar no puede ser descartada, aunque impresiona menos probable. Leve derrame pleural bilateral. Pequeñas adenopatías mediastínicas e hiliares de carácter inespecífico. Ateromatosis aortocoronaria y de arteria subclavia izquierda.